INFORME DE TC DE TÓRAX

ANTECEDENTES:
Dermatomiositis. Obs neoplasia oculta.

HALLAZGOS:
Vía aérea permeable. No se observan focos de condensación ni nódulos sospechosos. Opacidades lineales subpleurales atelectásicas bibasales. No se observa derrame pleural. Aorta de trayecto y calibre conservado. Arteria pulmonar de calibre normal (29 mm). Corazón normal. Moderado derrame pericárdico con densidad en rango líquido, con mínimo realce del pericardio. Linfonodos hiliares y mediastínicos de tamaño normal. Esófago de grosor conservado. Estructura ósea sin lesiones. Planos musculares de aspecto tomográfico conservado.

IMPRESIÓN:
Moderado derrame pericárdico. Bandas atelectásicas basales. Sin evidencias de enfermedad neoplásica en el tórax.